TC de tórax
Hallazgos: Engrosamiento liso y difuso de la pared de la tráquea y los bronquios principales con respeto de la pared posterior, que ha progresado en el lapso de 12 días, con un grosor máximo de 4mm. Calcificación lineal de algunos cartílagos traqueales. Colapso de un 75% de la tráquea, de un 95% del bronquio izquierdo y un 50% del bronquio intermedio al final de la espiración, con signos de atrapamiento aéro global en el pulmón izquierdo en fases espiratorias. En las imágenes del 21 de Enero se observa un halo hipodenso que rodea a los cartílagos costales, el que es de mayor grosor que sus estudios previos. Adenopatías en cadenas mamarias internas de mayor tamaño que las del 12 de Enero. Aumento del número y del tamaño de los linfonodos paratraqueales en comparación a imágenes previas. La aorta torácica es de calibre normal. El corazón es de tamaño normal. No observo alteraciones pericárdicas. El esófago torácico es de características tomográficas habituales. El lóbulo derecho del hígado exhibe una gruesa calcificación hacia posterior. En el control actual se observa drenaje venoso anómalo de la vena pulmonar superior derecha a vena cava superior.
Impresión: Hallazgos compatibles con policondritis recidivante y traqueobroncomalasia secundaria. Adenopatias de cadenas mamarias internas y paratraqueales. Drenaje venoso anómalo parcial. NOTA: Se avisa del caso a equipo médico de la unidad de broncopulmonar.